TC de tórax

Hallazgos:
Tráquea y bronquios principales permeables, de calibre conservado. Campos pulmonares sin imágenes de condensación. No se identifican nódulos pulmonares mayores de 3 mm. No se observa derrame pleural. Corazón de tamaño normal, sin derrame pericárdico. Grandes vasos mediastínicos de calibre y trayecto conservados. No se observan linfonodos mediastínicos aumentados de tamaño. Linfonodo calcificado axilar izquierdo. Esqueleto óseo torácico sin lesiones destructivas.

Impresión:
Examen sin evidencias de diseminación secundaria intratorácica.